TC de tórax
Hallazgos: Árbol tráqueo-bronquial principal permeable. No se observa imágenes de condensación. No se observa nódulos de aspecto mayores a 4 mm. No se observa derrame pleural. Corazón de tamaño normal. Pericardio sin alteraciones. Grandes vasos mediastínicos de trayecto y calibre conservado. Reservorio de quimioterapia sobreproyectado en la región pectoral izquierda, con extremo distal a nivel de vena cava superior. No se observa linfonodos mayores a 10 mm en la cavidad torácica. No se observa lesiones óseas en el esqueleto torácico traumáticas ni destructivas.
Impresión diagnóstica: Examen sin evidencias de diseminación intratorácica de primario conocido.